HALLAZGOS: Examen técnicamente adecuado, con buena opacificación de la arteria pulmonar y sus ramas. Defectos de llenado parcial y central en la rama para el lóbulo superior derecho, que se extiende hacia sus tres ramas segmentarias, compatibles con trombo. Tronco de la arteria pulmonar de 29 mm de diámetro. Cámaras cardiacas de tamaño conservado, con relación VD/VI < 1. Calcificaciones en el plano valvular aórtico. Ateromatósis aórtica y de vasos supraaórticos parcialmente calcificada. No se observan linfonodos mediastínicos aumentados de tamaño. Superficies pleurales y pericardio sin alteraciones. Árbol traqueo-bronquial principal permeable. Secreciones en tráquea. Pulmones hipoinsuflados, sin imágenes de condensación. Nódulos pulmonares sólidos de 4 mm en el segmento anterior del LSD (imagen 87) y segmento lateral del LM (imagen 116). No se observa nódulos de morfología sospechosa. Atelectasia subsegmentaria lingular. Bandas parenquimatosas y bronquiolectasias alteradas subpleurales en los lóbulos inferiores. Quiste aéreo pared fina subpleural apical derecho de 14 mm. Esqueleto torácico sin lesiones traumáticas ni infiltrativas evidentes. Cambios degenerativos de la columna dorsal.
IMPRESIÓN: Tromboembolismo pulmonar de aspecto agudo lobar y segmentario derecho, sin signos de sobrecarga ventricular derecha. Ateromatósis aórtica y de vasos supraaórticos.